TC de tórax

Hallazgos:
Tráquea y bronquios principales permeables. Parénquima pulmonar de volumen y arquitectura normales, no se reconocen nódulos pulmonares sospechosos. Reservorio para quimioterapia en pared torácica superior izquierda con extremo distal del catéter en vena cava superior. Aorta y arteria pulmonar de calibre normales. Corazón de tamaño conservado. El mediastino no se reconocen adenopatías. Superficies pleurales normales, no hay derrame pleural, ni pericárdico. En el esqueleto del tórax no se reconocen lesiones destructivas.

Impresión:
Sin evidencia de diseminación torácica de neoplasia conocida.